TC DE TÓRAX
DESCRIPCIÓN DE HALLAZGOS: Vía aérea principal permeable. No se observa imágenes de condensación ni nódulos sospechosos. Superficies pleurales y pericardio sin alteraciones. Grandes vasos mediastínicos de calibre conservado. Ateromatosis aórtica. Corazón de tamaño normal. Linfonodos mediastínicos de hasta 10 mm paratraqueales derechos. No se observan lesiones óseas destructivas en el esqueleto torácico. Tiroides aumentada de tamaño con pequeños nódulos hipodensos bilaterales. Muy pequeña hernia hiatal por deslizamiento. En los segmentos visibles del abdomen destaca una imagen lineal hipodensa en un corto segmento dell lumen de la aorta descendente infrarrenal.
IMPRESIÓN DIAGNÓSTICA: Ateromatosis aórtica. Bocio nodular. Imagen lineal endoluminal en aorta descendente infrarrenal, que pudiera corresponder a pequeño flap de disección.